DESCRIPCIÓN DE HALLAZGOS: Traquea y bronquios permeables, de calibre normal. Leve enfisema pulmonar de predominio paraseptal mayor en los lóbulos superiores. Se observan al menos 9 nódulos pulmonares que varían entre 3 y 10 mm de diámetro, el mayor de ellos ubicado en el lóbulo superior izquierdo, calcificado. No se observan focos de condensación. No se observa derrame pleural. Grandes vasos mediastínicos de trayecto y calibre conservado. Corazón de tamaño normal. Pericardio sin alteraciones. Linfonodos hiliares y mediastínicos de tamaño normal. No se observan lesiones óseas destructivas. Escoliosis.
IMPRESIÓN: Nódulos pulmonares bilaterales, de naturaleza indeterminada. El de mayor tamaño del lóbulo superior izquierdo está calcificado. Enfisema pulmonar.